TOMOGRAFÍA COMPUTADA DE TÓRAX
HALLAZGOS: Árbol traqueobronquial principal permeable. Parénquima pulmonar sin imágenes de condensación ni nódulos sospechosos. Nódulos sólidos pequeños calcificados bilaterales, de aspecto benigno. No se observa derrame pleural. Corazón de tamaño normal. Leve derrame pericárdico. Calcificación de arterias coronarias. Grandes vasos mediastínicos de trayecto y calibre normales. No se observa linfonodos mediastínicos aumentados de tamaño. Esófago dilatado con contenido alimenticio en su dos tercios inferiores. No se aprecia lesiones óseas traumáticas ni destructivas.
IMPRESIÓN DIAGNÓSTICA: Dilatación de esófago concordante con el antecedente clínico. Leve derrame pericárdico. Ateromatosis de arterias coronarias.